Informe de TC de tórax
Hallazgos: Árbol traqueo-bronquial principal permeable. No se observan foco de condensación. Nódulo sólido subpleural en el segmento superior del lóbulo inferior derecho de 8 mm (imagen 111) y otro nódulo poligonal en la cisura mayor derecha (imagen 165), sugerentes de linfonodos, intrapulmonares. No se observa derrame pleural ni pericárdico. Corazón levemente aumentado de tamaño, con relación cámaras derechas / cámaras izquierdas mayor de 1. Grandes vasos mediastínicos de calibre conservado. No se observan linfonodos mediastínicos mayores 10 mm. Hernia hiatal con ascenso del fondo y parte del cuerpo de cuerpo gástrico al tórax y tejido adiposo. En el esqueleto torácico no se observan lesiones óseas destructivas. En cuerpo vertebral T5 se identifica una lesión esclerótica compatible con foco de enostosis. Tiroides aumentada de tamaño, con pequeños nódulos hipodensos bilaterales.
Impresión: Examen sin evidencia de diseminación torácica. Hernia hiatal. Bocio nodular.